TOMOGRAFÍA COMPUTADA DE TÓRAX
DESCRIPCIÓN DE HALLAZGOS: Árbol traqueo-bronquial principal permeable, con algunas imágenes de impactación mucosa periféricas. Pulmones sin imágenes de condensación ni nódulos mayores de 5 mm. Tenues opacidades en vidrio esmerilado en el segmento posterior del LSD y peribroncovascular en el segmento apicoposterior del lóbulo superior izquierdo Atelectasia subsegmentaria medial en el lóbulo medio. Leve enfisema paraseptal y centrolobulillar. No se observa signos de enfermedad pulmonar intersticial. Superficies pleurales y pericardio sin alteraciones. Corazón de tamaño normal. Grandes vasos mediastínicos de trayecto y calibre normales. Placas de ateroma calcificadas marginales en el arco aórtico. Linfonodo paracardíaco derecho de 6 mm. No se observa otros linfonodos mediastínicos aumentados de tamaño. Esqueleto torácico sin lesiones destructivas ni infiltrativas evidentes. Tiroides de tamaño normal, con algunos nódulos hipodensos bilaterales de hasta 9 mm.
IMPRESIÓN: Leve enfisema pulmonar. Tenues opacidades en vidrio esmerilado en lóbulos superiores, posiblemente inflamatorias. Ateromatosis aórtica. Nódulos tiroideos bilaterales.